HALLAZGOS:
Árbol tráqueo-bronquial principal permeable. Dilatación de la arteria pulmonar de 32 mm. Placas de ateroma calcificadas en paredes de aorta y origen de los troncos supraaórticos. Enfisema paraseptal bilateral substancial y centrolobulillar leve. Derrame pleural bilateral leve, mayor a derecha. Atelectasia parcial de los segmentos basales de los lóbulos inferiores, con leve dilatación bronquial cilíndrica asociada y algunas opacidades en vidrio esmerilado en las regiones posteriores de los lóbulos superiores. No se observa condensaciones ni nódulos pulmonares. Corazón de tamaño normal. Arterias coronarias con placas de ateroma cálcico. Leve derrame pericárdico. No se observaron adenopatías. Pequeña hernia hiatal por deslizamiento. Lesión ósea en 7ma costilla izquierda expansiva de 53 x 36 mm, con componente de partes blandas, que destruye hueso cortical y se extiende al tejido adiposo extrapleural y al plano muscular intercostal adyacentes. Otras lesiones osteolíticas en tercio superior del cuerpo esternal, cuerpo de L1, con acuñamiento de éste y en los elementos posteriores de L1, con componente de partes blandas extenso en el canal raquídeo. Todas estas lesiones osteolíticas están descritas previamente.

IMPRESIÓN:
Lesiones óseas de aspecto agresivo en 7ma costilla izquierda, esternón y L1. Derrame pleural bilateral leve y leve derrame pericárdico, no descritos previamente. Enfisema pulmonar. Dilatación de la arteria pulmonar. Ateromatosis cálcica aórtica, supraaórtica y coronaria. Pequeña hernia hiatal.